TC de tórax
Hallazgos: Extenso enfisema de la pared torácica lateral izquierda y posterior, con drenajes ubicados a nivel de la región dorsal y axilar izquierda. Árbol traqueo bronquial principal permeable. Pequeño nódulo en “vidrio esmerilado” a segmento anterior de lóbulo superior derecho, de 4,8mm. No observo nódulos sólidos. No hay signos de derrame pleural ni neumotórax. En el mediastino no se observa adenopatías. La aorta y la arteria pulmonar son de calibre normal. No hay derrame pleural ni pericárdico. No observo lesiones óseas.
Impresión diagnóstica: Cambios post quirúrgicos en pared torácica y dorsal. Diminuto nódulo en “vidrio esmerilado”, de aspecto indeterminado, eventualmente controlar.